Hallazgos:
Examen técnicamente adecuado, con buena opacificación de la arteria pulmonar y sus ramas. No se observa defectos de llene en el árbol arterial pulmonar compatibles con trombos. Tronco de la arteria pulmonar de calibre normal, mide 20 mm de diámetro. Cámaras cardiacas de tamaño conservado, con relación VD/VI < 1. Árbol traqueo-bronquial principal permeable. No se identifica focos de condensaciónni nódulos sospechosos. Atelectasias bibasales. Se han resuelto los focos de vidrio esmerilado de los lóbulos superiores. No se observa derrame pleural. Grandes vasos mediastínicos de trayecto y calibre normal. Ateromatosis cálcica de arco aórtico y válvula aórtica. Corazón de tamaño normal. No se observa derrame pericárdico. No se observa linfonodos mediastínicos aumentados de tamaño. Sonda enteral con extremo distal en fondo gástrico. Hernia hiatal. Fracturas vertebrales múltiples y material quirúrgico en columna cervical inferior. Fracturas costales bilaterales en distintas etapas de evolución.

Impresión diagnóstica:
Examen sin evidencias de tromboembolismo pulmonar. Atelectasias bilaterales sin cambios. Nódulos pulmonares inespecíficos, sin cambios. Ateromatosis aórtica. Hernia hiatal.